Informe de TC de tórax
Hallazgos: Árbol tráqueo-bronquial principal permeable. Engrosamiento difuso de paredes bronquiales. Grandes vasos mediastínicos de trayecto y calibre normal. En el segmento anterior del lóbulo superior derecho se aprecia disminución de volumen y una banda lineal gruesa. En el segmento medial del lóbulo medio derecho se observan aumento de densidad en vidrio esmerilado, asociado a atelectasia paracisural derecha. Se observan varios focos de aumento de densidad peribronquial y periférico pequeños bilaterales en lóbulo superiores. Banda atelectásica inferior izquierda. No se observa derrame pleural. No se observa linfonodos mediastínicos aumentados de tamaño. Corazón de tamaño normal.
Impresión diagnóstica: Engrosamiento difuso de paredes bronquiales de aspecto inflamatorio. Las opacidades del parénquima son sugerentes de un proceso inflamatorio-infeccioso asociado.